TC de tórax
Hallazgos: Árbol tráqueo-bronquial principal permeable. Pulmones bien insuflados, sin imágenes de condensación ni nódulos sospechosos. Grandes vasos mediastínicos de trayecto y calibre normal. Superficies pleurales y pericardio sin alteraciones. Corazón de tamaño normal. No se observa linfonodos mediastínicos aumentados de tamaño. Esqueleto torácico sin lesiones agresivas. En segmentos visibles del abdomen se identifica una pequeña lesión hepatica con densidad líquida en el lóbulo derecho de 10 mm, que puede corresponder a un quiste y divertículos colónicos sin signos de complicación.
Impresión: Estudio torácico sin hallazgos patológicos. Lesión hepatica posiblemente quística y diverticulosis colónica.